Hallazgos: Tráquea y bronquios principales permeables. Atelectasia parcial de los lóbulos inferiores. No se observa focos de condensación ni nódulos sospechosos. Leve derrame pleural bilateral, mayor a derecha, este último en la zona declive presenta mayor densidad. Derrame pericárdico moderado con densidad espontánea mayor que el agua (en promedio 30 UH) Catéter venoso yugular izquierdo con su extremo distal en vena cava superior. Corazón de tamaño normal. Grandes vasos mediastínicos de trayecto y calibre normales. Linfonodos paracardíacos derechos levemente aumentados de tamaño hasta 6 mm. Algunos linfonodos cervicales inferiores y retropectorales levemente aumentados de tamaño. Pequeñas burbujas de gas en el mediastino anterior, con leve aumento de densidad del tejido adiposo de mediastino y subcutáneo de la línea media, posiblemente post punción esternal. Esqueleto torácico sin lesiones traumáticas ni infiltrativas evidentes. Leve líquido libre peritoneal perihepático, periesplénico y signos de edema periportal.
Impresión diagnóstica: Moderado hemopericardio. Leve derrame pleural bilateral mayor a derecha. Atelectasia parcial de los lóbulos inferiores. Pequeñas adenopatías cervicales inferiores y retropectorales. Mínima ascitis.